Tomografía computada de tórax

Hallazgos:
Examen técnicamente adecuado, con buena opacificación de la arteria pulmonar y sus ramas. No se observan defectos de llene en el árbol arterial pulmonar compatibles con trombos. Se ha repermeabilizado el fino defecto de llene en la rama subsegmentaria del segmento basal lateral del lóbulo inferior izquierdo. El tronco de la arteria pulmonar mide 21 mm de diámetro. Cámaras cardiacas de tamaño conservado, con relación VD/VI < 1. Grandes vasos mediastínicos de trayecto y calibre conservado. Leve ateromatosis mixta del arco aórtico y otras placas hipodensas en aorta descendente. Origen de arteria subclavia izquierda en arco aórtico, como variante. Superficies pleurales y pericardio sin alteraciones. Árbol traqueo-bronquial principal permeable. Pulmones adecuadamente insuflados, sin imágenes de condensación ni nódulos pulmonares sospechosos. Nódulo paracisural izquierdo (imagen 154), de similar tamaño, posiblemente linfonodo intrapulmonar. No se observa linfonodos mediastínicos aumentados de tamaño. Esqueleto torácico sin lesiones de aspecto agresivo.

Impresión:
Examen actual sin evidencia de tromboembolismo pulmonar. Se ha repermeabilizado el trombo subsegmentario basal lateral izquierdo del estudio previo. Leve ateromatosis aórtica..